Informe de TC de tórax

Hallazgos:
Tráquea y bronquios permeables, de calibre normal. Focos de aumento de densidad en vidrio esmerilado en el lóbulo superior derecho. Foco de condensación en el lóbulo inferior derecho, peribronquial. Condensación en segmentos basales del lóbulo inferior izquierdo. Derrame pleural con algunos signos de tabicación en la región superior. Discreto derrame pleural derecho. No se observan nódulos pulmonares. Grandes vasos de trayecto y calibre conservado. Arteriosclerosis aórtica y de arterias coronarias. Corazón de tamaño en limite superior. Pericardio sin alteraciones. Linfonodos mediastínicos e hiliares levemente aumentados de tamaño.

Impresión:
Condensación en el lóbulo inferior izquierdo y focos de condensación y vidrio esmerilado en el pulmón derecho, compatible con neumonia multifocal. Derrame pleural izquierdo con algunos signos de tabicación. Discreto derrame pleural derecho. Linfonodos mediastínicos hiliares aumentados de tamaño, con mayor probabilidad reactivo. Arteriosclerosis aórtica y de arterias coronarias.